Tomografía computada de tórax
Hallazgos: El árbol tráqueo bronquial principal izquierdo se observa permeable. Extenso derrame pleural derecho de bordes convexos en el aspecto superior que impresiona corresponder a signos de organización. Imagen compatible con probable coleccion intraparenquimatosa a nivel del lobulo inferior derecho de 33 x 48 mm con nivel hidroaéreo. Disminución de volumen del lóbulo inferior izquierdo asociado a derrame pleural izquierdo de carácter leve a moderado. Algunas opacidades intersticio-alveolares en segmento lingular de lóbulo superior izquierdo. Areas de enfisema centrolobulillar aisladas en forma bilateral. Ateromatosis cálcica aórtica y coronaria. Corazón de tamaño normal. Mínimo derrame pericárdico. Múltiples adenopatías mediastínicas de hasta 15 mm de diámetro.
Impresión: Imagen compatible con colección en lóbulo inferior derecho asociado a derrame con signos de organizacion Derrame pleural izquierdo de carácter leve a moderado asociado a atelectasia del lóbulo inferior izquierdo. Ateromatosis cálcica aórtica y coronaria. Mínimo derrame pericárdico. Adenopatías mediastínicas.